TOMOGRAFÍA COMPUTADA DE TÓRAX

HALLAZGOS:
Árbol tráqueo-bronquial principal permeable. Grandes vasos mediastínicos de trayecto y calibre normal. Pulmones hipoinsuflados, sin sombras de condensación. Nódulo de 4 mm en el segmento lateral del lobulo medio. Se observan tenues opacidades en vidrio esmerilado, en segmentos medial y posterior basal, del lóbulo inferior derecho, posiblemente por la hipoinsuflación. No se observa derrame pleural. No se observa linfonodos mediastínicos aumentados de tamaño. Corazón de tamaño normal. Estructura ósea sin alteraciones

IMPRESIÓN:
Nódulo de naturaleza indeterminada en el segmento lateral del lobulo medio.